Hallazgos: Árbol traqueo-bronquial principal permeable. Opacidades en vidrio esmerilado y focos de condensación de predominio periféricas, con focos peribroncovasculares, que comprometen todos los segmentos pulmonares de forma bilateral, algo mayores en el hemitórax derecho. No se observan nódulos pulmonares sospechosos. Superficies pleurales y pericardio sin alteraciones. Corazón de tamaño normal. El tronco de la arteria pulmonar mide 31 mm de diámetro. El resto de los grandes vasos mediastínicos de trayecto y calibre habitual. Leve ateromatosis aórtica. No se observan linfonodos mediastínicos aumentados de tamaño. Leve enfisema de las partes blandas de la región cervical derecha. Estructura ósea torácica sin lesiones de aspecto agresivo. Incidentalmente en las porciones visibles del abdomen se identifica menor densidad hepática en forma difusa y un cálculo renal de 5 mm en el grupo caliciario medio izquierdo, no obstructivo.
Impresión diagnóstica: Múltiples opacidades en vidrio esmerilado y focos de condensación bilaterales, compatibles con neumonía multifocal por Covid - 19. Leve mayor diámetro del tronco de la arteria pulmonar. Enfisema de las partes blandas cervicales derechas. Ateromatosis aórtica leve. Esteatosis hepática. Nefrolitiasis izquierda no obstructiva.